Informe de TC de tórax

Hallazgos:
Examen técnicamente adecuado, con buena opacificación de la arteria pulmonar y sus ramas. Defecto de llene parcial a nivel de la bifurcación de la arteria del lóbulo medio, de predominio excéntrico y con algunas reticulaciones. No se observan otros defectos de llene en el árbol arterial pulmonar. Tronco de la arteria pulmonar de 25 mm de diámetro. La arteria interlobar derecha mide 16mm Cardiomegalia con relación VD/VI < 1. Ateromatosis cálcica del cayado aórtivco. Troncos supraórticos sin alteraciones significativas. No se observan linfonodos mediastínicos aumentados de tamaño. Pericardio sin alteraciones. Árbol traqueo-bronquial principal permeable. Moderado derrame pleural bilateral asociada a atelectasia pasiva de los segmentos posteriores de los lóbulos inferiores. Opacidad difusa en vidrio esmerilado de ambos campos pulmonares asociado a engrosamiento septal liso. Pulmones moderadamente insuflados, con banda atelectásica a nivel del lóbulo medio y del lóbulo inferior izquierdo. Esqueleto torácico sin lesiones. Tiroides multinodular. Colelitiasis.

Impresión diagnóstica:
Tromboembolismo pulmonar que compromete la bifurcación de la arteria del lóbulo medio, asociado a atelectasia plana en el lóbulo medio. Signos de edema pulmonar agudo. Moderado derrame pleural bilateral. Cardiomegalia. Tiroides multinodular. Colelitiasis.